TOMOGRAFÍA COMPUTADA DE TÓRAX
HALLAZGOS: Aorta torácica permeable, con trayecto tortuoso. Calcificación de velos valvulares aórticos, lo que dado un score de calcio valvular de 6456 UA. Múltiples placas aorticas parietales calcificadas y no calcificadas, así como en vasos supraaórticos. En la aorta descendente se observa proximalmente placas no calcificadas ulceradas y un trombo mural no calcificado en la porción supradiafragmática, de bordes irregulares, ulcerado, que determina una estenosis de hasta 50%. No se observa flap de disección ni hematomas parietales. Medidas de la aorta: Segmento Medida (mm) Anillo valvular aórtico 26 x 31 Porción sinusal 39-42-40 Unión sino-tubular 37 - 39 Aorta ascendente proximal 41 x 44 Aorta ascendente distal 39 x 39 Arco aórtico transverso 33 x 34 Istmo 35 x 37 Aorta descendente 33 x 34 Tronco de la arteria pulmonar de 35 mm de diámetro. Corazón de tamaño normal. Extensas calcificaciones en arterias coronarias. Linfonodos mediastínicos de tamaño normal. Linfonodos hiliar derecho calcificados. Superficies pleurales y pericardio sin alteraciones. Árbol traqueo-bronquial principal permeable. Bronquiectasias cilindricas en segmento medial y lateral del lóbulo medio y en el segmento superior del lóbulo inferior derecho. Pulmones sin imágenes de condensación. Nódulo cisural izquierdo, triangular (imagen 145), sugerente de linfonodo intracisural. No se observa lesiones óseas destructivas en el esqueleto torácico. Estrecho contacto entre la tabla interna del cuerpo distal del esternón y el pericardio.
IMPRESIÓN: Extensa enfermedad ateromatosa aórtica y coronaria, con trombo luminal ulcerado en la aorta descendente que determina una estenosis de un 50%. Leve dilatación de raíz aórtica y aorta ascendente. Bronquiectasias en lóbulo medio y lóbulo inferior izquierdo. Dilatación del tronco de la arteria pulmonar. Signos de valvulopatía aórtica.